TC DE TÓRAX
DESCRIPCIÓN DE HALLAZGOS: Tráquea y bronquios principales permeables. Nódulo pulmonar fusiforme en relación a la cisura menor, de aproximadamente 7 mm de diámetro, con aspecto de linfonodo intra pulmonar. Tenues opacidades en vidrio esmerilado centrolobulillares en el lóbulo superior derecho de carácter inespecífico. Estructuras vasculares mediastínicas de trayecto y calibre normales. Silueta cardíaca de tamaño dentro de lo normal. Pericardio fino. No se observa linfonodos mediastínicos aumentados de tamaño.
IMPRESIÓN DIAGNÓSTICA: Sin evidencia de diseminación intratorácica de su enfermedad de base. Tenues opacidades en vidrio esmerilado inespecíficas, posiblemente de carácter inflamatorio. Nódulo paracisural con aspecto de linfonodo intrapulmonar, estable tamaño.